TC de tórax

Hallazgos:
Árbol traqueo-bronquial principal permeable. Adecuada insuflación pulmonar, sin focos de condensación ni nódulos sospechosos. Superficies pleurales y pericardio sin alteraciones. Grandes vasos mediastínicos de trayecto y calibre normales. Corazón aumentado de tamaño, principalmente cavidades auriculares. No se observa linfonodos mediastínicos aumentados de tamaño. Esqueleto torácico sin lesiones traumáticas ni destructivas. Dilatación de vena cava inferior y prominencia de venas hepáticas.

Impresión diagnóstica:
Cardiomegalia.